Informe de TC de tórax

Descripción de hallazgos:
Árbol tráqueo bronquial principal permeable. Grandes vasos mediastínicos de calibre y trayecto normal. Corazon de tamaño normal, leve derrame pericardico. Pulmones bien insuflados, no se observan imágenes de condensación. Pequeño nódulo de 4 mm en el segmento anterior del lóbulo superior derecho. No se observan adenopatías mediastínicas. Esófago de calibre y trayecto habitual. No se observa derrame pleural, ni engrosamientos parietales. Esqueleto torácico sin alteraciones.

Impresión:
Pequeño nódulo de naturaleza indeterminada en el segmento anterior del lóbulo superior derecho. Leve derrame pericardico.